TC de tórax
Hallazgos: Árbol tráqueo-bronquial principal permeable. Aumento difuso del grosor de las paredes bronquiales. Densidades en banda con leve distorsión de arquitectura del parénquima adyacente en el segmento apical del lóbulo superior derecho y lóbulos inferiores, de aspecto residual. No se observa imágenes de condensación ni nódulos mayores de 6 mm. Superficies pleurales y pericardio sin alteraciones. Corazón de tamaño normal. Grandes vasos mediastínicos de trayecto y calibre normales. No se observa linfonodos mediastínicos aumentados de tamaño. Incurvación escoliótica de convexidad a derecha y cambios degenerativos intervertebrales multisegmentarios de la comuna dorsal.
Impresión: Pequeñas bandas parenquimatosas pulmonares residuales bilaterales. Resto sin hallazgos significativos.